Hallazgos:
Árbol tráqueo bronquial principal permeable, con algunas secreciones en su lúmen. Nódulo pulmonar de 4 mm en el límite entre los segmentos anterior y lateral del lóbulo superior derecho (Imagen 162). Nódulo de 3 mm en el segmento ápico posterior, del lóbulo superior izquierdo (Imagen 68). Cambios de aspecto fibro - cicatricial con algunas bronquilectasias aparentemente por tracción en el segmento apical del lóbulo inferior izquierdo, adyacente se observa retracción pleural , y una fractura consolidada del arco posterior de la décima costilla ipsilateral. No se observan focos de condensación. No se observa otros engrosamientos pleurales. No hay derrame pleural. Corazón de tamaño normal. Vasos mediastínicos de calibre normal, permeables. Linfonodos mediastínicos de tamaño normal. Nódulo tiroideo izquierdo de 16 mm. Leve acuñamiento de la séptima vértebra dorsal.

Impresión:
Pequeños nódulos pulmonares de naturaleza indeterminada. Cicatriz parenquimatosa del lóbulo inferior izquierdo. Nódulo tiroideo izquierdo.